Informe de TC de tórax

Hallazgos:
Árbol traqueo- bronquial principal permeable. No se observa focos de condensación ni nódulos mayores de 5 mm. Pequeño nódulo de 2 mm en el segmento apical del lóbulo superior derecho (imagen 75), con aspecto de impactación mucosa. Superficies pleurales y pericardio sin alteraciones. Grandes vasos mediastínicos de trayecto y calibre normal. No se observa adenopatías mediastínicas. Esqueleto torácico sin lesiones traumáticas ni destructivas.

Impresión:
Examen sin evidencia de diseminación intratorácica.